Descripción de hallazgos: Se obtuvo adecuada representación de territorio arterial pulmonar con inyección de medio de contraste endovenoso. El tronco de la arteria pulmonar de calibre normal. Adecuada permeabilidad a este nivel subsegmentario. Relación de diámetro VD-VI mayor a 1 menor a 1. No hay derrame pericárdico. Aorta torácica de calibre normal, permeable. Arbol tráqueo bronquial principal permeable. No observo áreas de condensación pulmonar. No observo derrame pleural. Dilatación del esófago toracico.
Impresión: Examen sin evidencias de tromboembolismo pulmonar. Dilatación del esófago toracico.